TC de tórax

Hallazgos:
Arbol traqueo-bronquial principal permeable. No se observan imágenes de condensación ni nódulos. Opacidades subpleurales en ambos lóbulos inferiores, simétricas, secundarios a hipoinsuflación (disminuyen significativamente en la adquisición en prono). Superficies pleurales y pericardio sin alteraciones. Corazón de tamaño normal. Grandes vasos mediastínicos de calibre y trayecto normales. Ateromatosis aórtica leve. Elementos de sutura en relación a esófago-yeyuno-anastomosis. No se observan linfonodos mediastínicos aumentados de tamaño. Esqueleto torácico sin lesiones traumáticas ni destructivas.

Impresión:
Ateromatosis aórtica.